DESCRIPCIÓN DE HALLAZGOS:
Nódulo de 5 mm. en el segmento medial del lóbulo medio. Nódulo de 5 mm. en el segmento superior del lóbulo inferior derecho. Nódulo de 4 mm. en el segmento lateral de este mismo lóbulo y otro de 5 mm. en este mismo segmento. Nódulo de 4 mm. en la língula. Nódulo de 4 mm. en el segmento antero-medial del lóbulo inferior izquierdo y de 5 mm. en el segmento posterior de este mismo lóbulo. No se observan focos de condensación. Superficies pleurales normales. Grandes vasos de configuración y calibre conservado. Corazón de tamaño normal. Linfonodos paratraqueales superiores y pre-vasculares aumentados de tamaño de hasta 10 mm. de diámetro. Adenopatías confluentes en relación a la cadera mamaria derecha de 2.2 x 1.4 cm. Adenopatías paracardíacas. Linfonodos axilares y cervicales inferiores de tamaño normal.

IMPRESIÓN DIAGNÓSTICA:
Nódulos pulmonares bilaterales y adenopatías mediastínicas, más probablemente por compromiso neoplásico secundario.